TC de tórax
Hallazgos: Vía aérea central permeable, de calibre normal. Parénquima pulmonar de volumen y arquitectura conservados, no observo signos de fibrosis pulmonar. No observo nódulos pulmonares sospechosos. Escasos micronódulos pulmonares de distribución perilinfática no confluentes, de predominio en lóbulos superiores. Corazón y vasos mediastínicos de calibre normal, no observo linfonodos mediastínicos aumentada de tamaño. No hay derrame pleural ni pericárdico. Moderados cambios degenerativos disco vertebrales dorsales.
Impresión: Tenue alteración micronodular pulmonar, consistente con neumoconiosis simple de extensión muy limitada.